TC de tórax

Hallazgos:
Examen técnicamente adecuado, con buena opacificación de la arteria pulmonar y sus ramas. No se observan defectos de llene en el árbol arterial pulmonar compatibles con trombos. Tronco de arteria pulmonar de 22 mm de diámetro. Corazón de tamaño conservado, con relación VD/VI menor a 1. Grandes vasos mediastínicos de calibre trayecto normales. Ateromatosis del arco aórtico. No se identifican adenopatías mediastínicas. Árbol traqueo-bronquial principal permeable. Pulmones adecuadamente insuflados. Leve enfisema paraseptal y centrolobulillar de predominio en lóbulos superiores. Masa pulmonar en segmento superior del lóbulo inferior izquierdo, que mide 25 x 16 mm presenta bordes espiculados y centro cavitado. Nódulo subsólido de 14 mm en el segmento basal anteromedial del lóbulo inferior izquierdo. Leve derrame pleural derecho. Masa de partes blandas en la pared torácica derecha mal definida de aproximadamente de 80 x 18 mm de diámetro con compromiso de la quinta costilla y la pleura parietal adyacente. Leve edema y linfonodos en el tejido subcutáneo circundante. No se observan otras lesiones óseas.

Impresión:
Examen negativo para tromboembolismo pulmonar. Masa pulmonar neoplásica cavitada en el lóbulo inferior izquierdo con nódulo subsólido adyacente. Leve derrame pleural derecho. Leve enfisema centrolobulillar y paraseptal. Masa de partes blandas en la pared torácica derecha, con compromiso costal y pleural. Ateromatosis aórtica.